TC de tórax
Descripción de hallazgos: Secreciones en tráquea. Tubo traqueal situado a 47 mm de la carina. Persiste moderado derrame pleural derecho, sin signos de organización, de similar cuantía respecto a estudio previo y leve disminución de derrame pleural izquierdo. No se observa neumotórax. Corazón de tamaño normal. Grandes vasos mediastínicos de trayecto y calibre normales. No se observan linfonodos mediastínicos aumentados de tamaño. Esqueleto torácico sin lesiones traumáticas ni infiltrativas. Pequeños nódulos tiroideos hipodensos. Varices adyacentes al esófago distal. Sonda enteral con extremo distal intraabdominal. Catéter venoso central derecho con extremo distal en vena braquiocefálica derecha.
Impresión diagnóstica: Derrame pleural bilateral, moderado a derecha y leve a izquierda. Nódulos tiroideos. Varices periesofágicas.